INFORME DE TC DE TÓRAX

HALLAZGOS:
Examen técnicamente adecuado, con buena opacificación de la arteria pulmonar y sus ramas. No se observan defectos de llene en el árbol arterial pulmonar compatibles con trombos. Tronco de la arteria pulmonar de 27 mm de diámetro. Cámaras cardiacas aumentada de tamaño conservado, con relación VD/VI < 1. Grandes vasos mediastínicos sin alteraciones. Extensa ateromatosis parietal calcica aortica. Linfonodos mediastinicos aumentados de tamaño, los de mayor tamaño se ubican el la región pretraqueal y subcarinal, miden hasta 22 mm. Superficies pleurales y pericardio sin alteraciones. Árbol traqueo-bronquial principal permeable. Pulmones adecuadamente insuflados. Focos de condensación en ambos segmentos anteriores de los lóbulos superiores y en el lóbulo medio, asociado a pequeñas opacidades en vidrio esmerilado lingulares. Nodulos de distribución centrolobulillar, con disposición en arbol en brote en el segmento posterior del LSD y en el lóbulo medio. Atelectasias subsegmentarias basales izquierdas. Esqueleto torácico sin lesiones.

IMPRESIÓN:
Examen sin evidencias de tromboembolismo pulmonar. Cardiomegalia. Extensa ateromatosis parietal calcica aortica. Linfonodos mediastinitos aumentados de tamaño. Los hallazgos descritos en relación al parénquima pulmonar, pueden estar en el contexto de una patología infecciosa ¿TBC?. Correlacionar con examenes de laboratorio y controlar.